Hallazgos:
Traquea y bronquios principales permeables y de calibre conservado. Los pequeños nódulos pulmonares visualizados en ambos pulmones, en exámenes previos no presentan variaciones significativas, el mayor de ellos se ubica en el lóbulo inferior izquierdo y mide 5 mm. El resto es de menor tamaño. No se observan focos de condensación ni signos de enfermedad intersticial. Superficies pleurales normales. Grande vasos de configuración y calibre conservado. Corazón de tamaño normal. No se observan linfonodos hiliares o mediastínicos aumentados de tamaño.

Impresión diagnóstica:
Ca renal operado. Control nódulos pulmonares sin cambios al comparar con estudio previo.